TC DE TÓRAX
HALLAZGOS: Examen técnicamente adecuado, con buena opacificación de la arteria pulmonar y sus ramas. Dilatación y defectos de llene centrales en la rama principal pulmonar derecha, arteria lobar superior derecha con extensión ramas segmentarias y subsegmentarias y ramas para los segmentos basales posterior y superior del LID, compatibles con trombos. Tronco de la arteria pulmonar de calibre normal, mide 25 mm de diámetro. Leve aumento de tamaño de las cámaras cardiacas derechas. No se observa linfonodos mediastínicos aumentados de tamaño. Superficies pleurales y pericardio sin alteraciones. Finas bandas atelectásicas bibasales. Tráquea y bronquios principales permeables. No se observa imágenes de condensación ni nódulos pulmonares de aspecto sospechoso. Esqueleto torácico sin lesiones infiltrativas. Fracturas costales izquierdas no desplazadas, con signos de consolidación en evolución. Leve disminución de altura de las plataformas superiores de cuerpos vertebrales T8 y T9.
IMPRESIÓN: Tromboembolismo pulmonar agudo derecho, según lo descrito, con algunos signos tomográficos de sobrecarga cardiaca derecha. Fracturas costales izquierdas. Leve acuñamiento de cuerpos vertebrales dorsales medios.